TC de tórax

Hallazgos:
Tráquea y bronquios principales permeables. Aorta y coronarias con escasas calcificaciones marginales en su pared. Tronco de la arteria pulmonar de calibre aumentado, mide 32 mm de diámetro máximo. También se observa aumento relativo de calibre en las arteria pulmonares segmentarias. Aorta de calibre y trayecto conservados. No se observa condensación ni nódulos de aspecto sospechoso. No se observa derrame pleural. No se observa linfonodos mediastínicos aumentados de tamaño. Corazón de tamaño normal. No se observa derrame pericárdico. Esqueleto torácico sin lesiones traumáticas ni destructivas.

Impresión:
Aumento de calibre del tronco de la arteria pulmonar sugerente de Hipertensión pulmonar. Leve ateromatosis aortica y coronaria.